INFORME DE TC DE TÓRAX
DESCRIPCIÓN DE HALLAZGOS: Vía áerea principal permeable. No se observan focos de condensación ni nódulos pulmonares mayores a 4mm. Bandas parenqumatosas atelectásicas-cicatriciales en el lóbulo medio, lingula asociadas a leve dilatación bronquial. Superficies pleurales y pericardio sin alteraciones. Corazón de tamaño normal. Grandes vasos mediastínicos de calibre y trayecto conservado. Pequeñas placas ateromatosas calcificadas en el arco aórtico y pacas de ateroma no calcificadas en la aorta descendente, no significativas. No se identifican adenopatías hiliares ni mediastínicas. Espondilosis de la columna dorsal. No se observan lesiones óseas traumáticas ni destructivas.
IMPRESIÓN: Bandas atelectásicas-cicatriciales en lóbulo medio y língula. Ateromatosis aórtica.